Hallazgos:
Tráquea y bronquios principales permeables. Oclusión del bronquio lobar para el lóbulo medio y bronquio segmentario basal, medial del lóbulo inferior derecho. Atelectasia completa del lóbulo medio, con una imagen tumefacta hipodensa en su región central, con extensión al segmento lateral, que mide aproximadamente 3.2 cm, sin bien la estimación de su tamaño puede no ser precisa debido a la presencia de atelectasia en el parénquima adyacente. Imágenes de broncograma mucoso en el segmento medial del lóbulo medio. Engrosamiento medular de septos interlobulillares en el campo pulmonar derecho con aspecto de linfangitis. Innumerables nódulos de distintos tamaños con distribución al azar en ambos campos pulmonares compatibles con implantes secundarios por vía hematógeno. Adenopatías con centro necrótico en la región subcarinal hilio pulmonar derecho, paratraqueales superiores inferiores y pre aórticas. Derrame pleural derecho de leve cuantía. No observo realce de las hojas pleurales. Numerosas lesiones óseas líticas costales bilaterales y en cuerpos vertebrales dorsales. Corazón de tamaño normal, no observo derrame pericárdico. Vena cava superior permeable al igual que ambos tronco venosos. Adenopatías cervicales inferiores bilaterales.

Impresión diagnóstica:
Hallazgos sugerentes de una neoplasia con diseminación hematógena pulmonar, nodal al mediastino y cervical inferior, implantes óseos y derrame pleural derecho. La lesión descrita en la región central del lóbulo medio podría corresponder a la lesión primaria (neoplasia broncogénica).